TC DE TÓRAX
DESCRIPCIÓN DE HALLAZGOS: Examen técnicamente adecuado, con buena opacificación de la arteria pulmonar y sus ramas. Se aprecia defecto de llene central y dilatación vascular en ramas de la arteria pulmonar subsegmentaria apical, segmentaria medial y lateral del lóbulo medio, segmentarias superior, basal posterior y basal medial del lóbulo inferior derecho. También se aprecian defectos de llene en la rama segmentaria para el segmento antero medial izquierdo. Tronco de la arteria pulmonar de 22 mm de diámetro. Cámaras cardiacas de tamaño conservado, con relación VD/VI < 1. Pequeña cantidad líquido pericárdico. Grandes vasos mediastínicos sin alteraciones. No se observan linfonodos mediastínicos aumentados de tamaño. No se identifica derrame pleural. Tráquea y bronquios principales permeables. Área de condensación de bordes irregulares y de forma esférica en el segmento superior del lóbulo inferior derecho, sugerente de infarto pulmonar. También se observa otras área de condensación de menor tamaño en segmentos posterior derecho y patrón en mosaico basal bilateral. No se observan nódulos mayores de 5 mm. Esqueleto torácico sin lesiones traumáticas ni destructivas evidentes.
IMPRESIÓN DIAGNÓSTICA: Tromboembolismo pulmonar segmentario - subsegmentario bilateral, sin signos de sobrecarga derecha, que determina un infarto pulmonar del segmento superior del lóbulo inferior derecho.